Hallazgos: Mieloma múltiple, enfermedad extramedular, control post tercer ciclo. Hallazgos. Vía aérea principal permeable. Enfisema paraseptal sustancial y trazas de enfisema centroacinar. No se observa focos de condensación ni nódulos pulmonares de carácter sospechoso. Grandes vasos mediastínicos permeables y de calibre normal. Placa ateromatosa hipodensa en el origen de la arteria subclavia izquierda, que estenosa aproximadamente un 50% del calibre del lumen. Corazón de tamaño normal, no se observa derrame pericárdico. Superficie pleural lisa, sin derrame. No es visible la lesión de la grasa extrapleural del tercer espacio intercostal derecho y la lesión más caudal prácticamente ha desaparecido, corresponde a una imagen plana de 6 mm de espesor. La lesión sólida de partes blandas retrocrural derecha mide 24 mm y previamente medía 26 mm, contacta sin invadir la vértebra adyacente y el diafragma. Sin lesiones óseas de carácter agresivo. Ginecomastia.
Impresión: Resolución casi completa de las lesiones de partes blandas intercostales derechas y discreta disminución de tamaño de la lesión retrocrural derecha. Ateromatosis del origen de la arteria subclavia izquierda. Enfisema pulmonar.